Hallazgos: Tráquea y bronquios principales permeables. Grandes vasos mediastínicos de trayecto y calibre normal. Calcificaciones en el arco aórtico y aorta descendente. No se observa calcificaciones en aorta ascendente y raíz aórtica. Stent en arteria circunfleja. Finas calcificaciones en territorio de arteria coronaria DA. Corazón de tamaño normal. Pericardio fino. No se observa zona de contacto con el esternón.